Tomografía computada de tórax

Descripción de hallazgos:
Arteria pulmonar permeable y de calibre normal así como sus ramas principales y segmentarias sin imágenes de TEP Aorta permeable y de calibre normal. Corazón de tamaño conservado sin derrame pericardico. Campos pulmonares de transparencia normal sin imágenes de condensación. No hay derrame pleural.

Impresión:
Examen negativo para TEP